TC de tórax
Descripción de hallazgos: Tubo de traqueostomía bien posicionado. Tráquea permeable. Ocupación por secreciones del bronquio para el lóbulo inferior derecho y bronquios segmentarios. Tubo de drenaje pleural derecho sin cambios de posición, con extremo distal en contacto con la pared posterior del tercio apical del espacio pleural. Persiste neumotórax derecho moderado de igual cuantía que en examen previo con aparentemente algunas loculaciones en la región medial y superior, que no han variado. Focos de condensación bilaterales de predominio basal en, opacidad en vidrio esmerilado y opacidades nodulares centrolobulillares en el lóbulo superior, de leve mayor cuantía a derecha. Sin mayores cambios a izquierda. Derrame pleural bilateral moderado, de leve menor cuantía. Grandes vasos mediastínicos de calibre y trayecto normales. Leve cantidad de líquido y burbujas de gas en el mediastino superior rodeando la vía aérea. Corazón de tamaño normal. Derrame pericárdico moderado sin cambios. Catéter venoso central derecho insinuado en la aurícula derecha. No se observan linfonodos mediastínicos mayores de 10mm. Esqueleto torácico sin lesiones destructivas ni infiltrativas. Sonda enteral avanzada abdomen. Material de sutura en la base pulmonar derecha.
Impresión diagnóstica: Focos de condensación bilaterales, a derecho de leve mayor cuantía, con signos de obstrucción bronquial por secreciones en el lóbulo inferior derecho. Neumotórax derecho sin cambios. Derrame pleural bilateral moderado, de leve menor cuantía. Derrame pericárdico sin cambios.